Informe de TC de tórax
Hallazgos: Artefacto por movimiento cardíaco. Contraste subóptimo de la arteria pulmonar y sus ramas, estas condiciones, se observa dilatación y defectos de llenado en ramas para los segmentos anterior y posterior del lóbulo superior derecho, lateral del lóbulo medio y basales medial y posterior del lóbulo inferior derecho, compatibles con trombos. Otros defectos similares en ramas subsegmentarias apicoposterior de lóbulo superior izquierdo, basales posterior y lateral del lóbulo inferior izquierdo. Dilatación de la arteria pulmonar hasta 39 mm y corazón con aumento de tamaño de las cámaras derechas, hallazgos que están presentes desde el examen de ingreso. No se observa derrame pericárdico. Aumento leve de tamaño de la atelectasia del lóbulo inferior izquierdo. El resto del examen no muestra nuevos hallazgos relevantes que consignar.
Impresión diagnóstica: Tromboembolismo pulmonar de aspecto agudo segmentario y subsegmentario bilateral. Signos de hipertensión pulmonar, conocidos.